Tomografía computada de tórax
Descripción de hallazgos: Árbol traqueobronquial permeable con engrosamiento parietal hasta bronquios principales. Enfisema centrolobulillar moderado y enfisema paraseptal leve de predominio apical. No se observan focos de condensación ni nódulos. No se observa derrame pleural. Atelectasias subsegmentarias basales izquierdas. Se ha resuelto engrosamiento pleural. Pericardio sin alteraciones Corazón de tamaño normal Grandes vasos mediastínicos de calibre y trayecto conservado. Linfonodos mediastínicos de tamaño normal. Se ha resuelto las adenopatías hiliares y mediastínicas. Esqueleto torácico sin lesiones infiltrativas evidentes.
Impresión: Derrame pleural resuelto. Enfisema pulmonar moderado. Le